TC DE TÓRAX
DESCRIPCIÓN DE HALLAZGOS: Vía aérea superior y bronquios principales permeables. Calibre conservado. Corazón de configuración normal. No se observa derrame pericárdico. Tejido tímico remanente en el mediastino anterior. No se identifican adenopatías hiliares ni mediastínicas. Linfonodos axilares bilaterales, menores de 10 mm de diámetro menor. Múltiples imágenes nodulares mal delimitadas, predominantemente de opacidad en vidrio esmerilado, distribuidas en ambos pulmones, de manera difusa en todos los segmentos. No se observa derrame pleural ni neumotórax.
IMPRESIÓN DIAGNÓSTICA: Compromiso parenquimatoso pulmonar bilateral multifocal con hallazgos compatibles con neumopatía COVID19.